TOMOGRAFÍA COMPUTADA DE TÓRAX
DESCRIPCIÓN DE HALLAZGOS: Examen técnicamente adecuado, con buena opacificación de la arteria pulmonar y sus ramas. No se observan defectos de llene en el árbol arterial pulmonar compatibles con trombos. Tronco de la arteria pulmonar de calibre normal, mide 22 mm de diámetro. Cámaras cardiacas de tamaño conservado, con relación VD/VI < 1. Algunas calcificaciones en arterias coronarias. Adenopatías mediastínicas bilaterales e hiliares derechas, la de mayor tamaño en el hilio, de 15 mm. Superficies pleurales y pericardio sin alteraciones. Árbol traqueo-bronquial principal permeable. Engrosamiento bronquial asociado a algunas impactaciones mucosas. Focos de relleno alveolar en lóbulos inferiores, mayor a derecha y nodulillos centrolobulillares algunos constituyendo imagen de "árbol en brote" en el lóbulo superior derecho, lóbulo medio y en lóbulos inferiores. Esqueleto torácico sin lesiones infiltrativas evidentes. Secuelas de fracturas costales.
IMPRESIÓN: Examen sin evidencias de tromboembolismo pulmonar. Signos de bronquiolitis infecciosa bilateral y focos de condensación en lóbulos inferiores. Adenopatías mediastínicas bilaterales e hiliares derechas. Ateromatosis coronaria.